Tomografía computada de tórax

Hallazgos:
Se logra suficiente contraste a nivel de arteria pulmonar y ramas segmentarias. No se observan defectos de llene sugerentes de trombos en ramas principales ni segmentarias. Arteria pulmonar a nivel de la bifurcación de calibre normal, con diámetro de 29 mm. Aorta de calibre normal, con placas de ateroma, algunas con calcificaciones. Vasos arteriales supraaórticos elongados. Vena cava inferior impronta el septo interauricular. Cámaras cardiacas de tamaño normal, sin desviación de septo y con relación VD/VI menor a 1. No se observa derrame pleural. Árbol tráqueo-bronquial principal permeable. Pulmones sin focos de condensación ni nódulos. Áreas de mayor atenuación en la periferia de ambos campos pulmonares, asociada a engrosamiento de las paredes bronquiales, sugerentes de bronquiolitis, No se observa linfonodos mediastínicos aumentados de tamaño. Múltiples imágenes focales hepáticas de aspecto quístico, algunas de aspecto complejo.

Impresión:
Examen sin evidencia de tromboembolismo pulmonar a nivel de ramas principales y segmentarias. Signos de enfermedad pulmonar difusa de vía aérea pequeña.